TOMOGRAFÍA COMPUTADA DE TÓRAX
HALLAZGOS: Árbol tráqueo-bronquial principal permeable. Grandes vasos mediastínicos de trayecto y calibre normal. Cateter de quimioterapia con su extremo distal en vena cava superior. Pequeños nodulos pulmonares calcificados de aspecto benigno. Bandas atelectasicas en el lobulo inferior izquierdo. No se observa derrame pleural. No se observa linfonodos mediastínicos aumentados de tamaño. Corazón de tamaño normal.
IMPRESIÓN: Sin evidencias de diseminacion intratoracica de su enfermedad de base.